Tomografía computada de tórax
Hallazgos: Árbol traqueo-bronquial principal permeable. No se observan focos de condensación. Bandas atelectásicas en bases pulmonares. Estabilidad de los nódulos sólidos pulmonares, como p.ej. el del segmento basal lateral izquierdo (imagen 236) y otro lingular (imagen 134). No han aparecido nuevos nódulos pulmonares. Nódulos subpleurales izquierdos calcificados, benignos. No se observa derrame pleural. Pericardio sin alteraciones. Corazón de tamaño normal. Tenues calcificaciones coronarias Grandes vasos mediastínicos de trayecto y calibre conservado. No se observan linfonodos mediastínicos aumentados de tamaño. Cambios degenerativos dorsolumbares. Fractura antigua consolidada del arco posterior de la onceava costilla izquierda. Pequeñas lesiones hepáticas hipodensas en el segmento II y otra subcapsular en lóbulo derecho que miden 13 y 8 mm respectivamente, no en presentes en tomografía previa, posiblemente quísticas.
Impresión: Estudio pulmonar sin hallazgos patológicos significativos. Estabilidad de los nódulos sólidos pulmonares respecto a tomografía de 2015, lo que traduce su naturaleza probablemente benigna.